Tomografía computada de tórax

Hallazgos:
Examen limitado por artefacto de movimiento respiratorio. Vía aérea central permeable, de calibre conservado. Acentuada alteración difusa de la arquitectura pulmonar caracterizada por panalización cortical, algunas áreas periféricas de consolidación, bronquiectasias y bronquiolectasias por tracción. Mínimo neumotórax bilateral. Escaso neumomediastino en la región subcarinal. Aorta torácica y arteria pulmonar de calibre normales. Corazón de tamaño normal. No observo lesión ósea traumática, ni destructiva.

Impresión:
Enfermedad pulmonar difusa fibrosa de patrón consistente con UIP. Pequeños focos de consolidación periférica , pueden representar componente de neumonía organizada o bien sobreinfección. Neumotórax laminar bilateral. Leve neumomediastino.